DESCRIPCIÓN DE HALLAZGOS: Traquea y bronquios permeables, de calibre conservado. Parénquima pulmonar de estructura normal, sin focos de condensación. Pequeño nódulo subpleural en el lóbulo medio, sin cambios. Banda atelectásica basales bilaterales sin variaciones. No se observa derrame pleural. Grandes vasos del mediastino de trayecto y calibre conservado. Corazón de tamaño normal. Pericardio sin alteraciones. Linfonodos hiliares y mediastínicos de tamaño normal. No se observan adenopatías supraclaviculares o axilares. No se observan lesiones óseas destructivas. Reservorio de quimioterapia en region pectoral izquierda, con extremo distal del cateter en vena cava superior.
IMPRESIÓN DIAGNÓSTICA: Pequeño nódulo pulmonar derecho sin cambios al comparar con estudio previo.